Informe de TC de tórax

Hallazgos:
Estudio no gatillado. Aorta torácica de calibre normal, sin imágenes parietales hiperdensas ni flap de disección. Orígenes de los troncos supraaórticos permeables y de calibre normal. Tronco de la arteria pulmonar de calibre normal, sin trombos en sus ramas principales. Corazón de tamaño normal. No se observa derrame pericárdico. Linfonodos mediastínicos de tamaño normal. No se observa derrame pleural. Vía aérea principal permeable. No se observa focos de condensación ni nódulos pulmonares sospechosos. Esqueleto torácico sin lesiones destructivas. Incurvación escoliótica de columna dorsal de convexidad derecha.

Impresión:
Sin hallazgos patológicos.